Informe de TC de tórax

Descripción de hallazgos:
Árbol traqueo-bronquial principal permeable. Pulmones hipoinsuflados. Opacidades nodulares y en vidrio esmerilado en segmento anterior del LSD, que pueden estar en contexto de contusión pulmonar. Opacidades reticulares subpleurales en las zonas mas declives de ambos lóbulos inferiores, probablemente por hipoventilación. Superficies pleurales y pericardio sin alteraciones. Corazón de tamaño normal. Grandes vasos mediastínicos de trayecto y calibre normales. No se observan linfonodos mediastínicos aumentados de tamaño. Esqueleto torácico sin lesiones.

Impresión diagnóstica:
Opacidades nodulares y en vidrio esmerilado en el LSD, que pueden estar en contexto de contusión pulmonar.